Tomografía computada de tórax
Descripción de hallazgos: Gran masa mediastínica de aspecto neoplásico que engloba pericardio, corazón, grandes vasos mediastínicos, tráquea y bronquios principales, extendiéndose hacia cefálico a través de los espacios carotideos. Vía aérea permeable, identificando un segmento de menor calibre a nivel subglótico por compresión de dicha lesión. Numerosos nódulos pulmonares bilaterelaes de distribución al azar sólidos, subsólidos y algunos en vidrio esmerilado. Se observa en el segmento basal lateral del lóbulo inferior derecho una masa pulmonar cavitada y de bordes espiculados de 4 cm de diámetro. Enfisema paraseptal de predominio apical derecho y en segmentos basales posteriores. Grandes vasos mediastínicos englobados por la lesión descrita, conservan su trayecto habitual. Arterias carótidas en sus segmento visibles se observan permeables, disminuidas de calibre. Signos de trombosis de la vena yugular izquierda. Linfoadenopatías mediastínicas subcarinales, retrocrurales e hiliares bilaterales. Derrame pleural bilateral. Fracturas antiguas de las 6° a 9° costillas derechas.
Impresión diagnóstica: Masa mediastínica de aspecto neoplásico según lo descrito. Considerar dentro de los diagnósticos diferenciales origen linfoproliferativo. Nódulos pulmonares bilaterales de naturaleza indeterminada. Masa pulmonar basal derecha de posible origen neoplásico. Linfoadenopatías mediastícas, hiliares y retrocrurales. Enfisema pulmonar. Trombosis de la vena yugular izquierda. Fracturas costales derechas antiguas.